TC de tórax

Hallazgos:
Árbol tráqueo bronquial principal permeable. No se observa focos de condensaciones ni nódulos pulmonares sospechosos. Superficie pleural y pericardio sin alteraciones. Grandes vasos mediastínicos de calibre y trayecto normal. Corazón de tamaño normal. Linfonodos mediastínicos de tamaño conservado. Escaso tejido tímico en el mediastino anterior. Esqueleto torácico sin lesiones óseas traumáticas ni infiltrativas evidente.

Impresión:
Examen sin evidencia de diseminación intratorácica primario conocido.